TC de tórax
Hallazgos: Leve derrame pleural izquierdo, de franca menor cuantía con respecto a examen previo. Catéter multipropósito en región basal posterior izquierda, bien posicionado. Regresión significativa de las múltiples opacidades en vidrio esmerilado y resolución de los focos de relleno de alveolar peribroncovasculares del pulmón derecho. Reexpansión parcial del lóbulo inferior izquierdo y língula. Árbol traqueo-bronquial principal permeable. Pericardio sin alteraciones. Corazón de tamaño normal. Ateromatosis de vasos coronarios y en el plano valvular aórtico. Grandes vasos mediastínicos de trayecto y calibre normales. Persiste algunos linfonodos mediastínicos levemente aumentados de tamaño. Catéteres venosos yugular derecho e izquierdo, con extremos distales en vena cava superior. Material de sutura en el esófago distal.
Impresión: Regresión significativa de las opacidades de vidrio esmerilado y resolución de los focos de condensación pulmonares derechas. Leve derrame pleural izquierdo. Ateromatosis coronaria.